TOMOGRAFÍA COMPUTADA DE TÓRAX
ANTECEDENTES: Control de nódulo pulmonar.
HALLAZGOS: Tráquea y bronquios permeables, de calibre normal. Patrón intersticial visualizado previamente sin cambios. En el lóbulo inferior izquierdo persiste un nódulo de 5 mm sin cambios al comparar con estudio previo (imagen 104). Corazón y grandes vasos sin variaciones. No se observan linfonodos mediastínicos o hiliares aumentados de tamaño.
IMPRESIÓN DIAGNÓSTICA: Nódulo pulmonar sin cambios al comparar con estudio anterior.